Hallazgos:
Vía aérea principal permeable. Pulmones sin imágenes de condensación. Pequeño nódulo en vidrio esmerilado de 4 mm en el segmento anterior del lóbulo superior derecho (imagen 125). No se observa nódulos de aspecto sospechoso. Corazón de tamaño normal, ateromatosis coronaria. Pericardio sin alteraciones. No se observa derrame pleural. Grandes vasos mediastínicos de calibre y trayecto conservado. Aorta con calcificaciones parietales. No se observa linfonodos mediastínicos aumentados de tamaño. Esqueleto torácico sin lesiones traumáticas ni infiltrativas. Nódulo tiroideo derecho hipodenso de 10 mm.

Impresión diagnóstica:
Ateromatosis aórtica y coronaria. Nódulo tiroideo derecho.